TC de tórax
Hallazgos: Árbol tráqueo-bronquial principal permeable. Leve a moderada cantidad de opacidades reticulares periféricas, en ambos campos pulmonares mayores a izquierda, que predominan en los segmentos posterior del LSD, ápicoposterior del LSI, língula y en las bases pulmonares, sin cambios significativos. Estas lesiones se asocian a tenues opacidades en vidrio esmerilado. Se han agregado algunos pequeños focos de condensación periféricos y peribroncovasculares en la língula y en ambos lóbulos inferiores. No se observan focos de condensación. No se observan nódulos sospechosos. Bandas atelectásicas subsegmentarias bilaterales. No se observa derrame pleural ni pericárdico Grandes vasos mediastínicos de trayecto y calibre normal. Vía venosa en vena cava superior. Corazón de tamaño normal. No se identifican adenopatías mediastínicas Ateromatosis calcificada de arterias coronarias. Esqueleto torácico sin lesiones óseas traumáticas ni destructivas. Hernia hiatal por deslizamiento.
Impresión: Examen sin hallazgos sugerentes diseminación en el tórax. Signos de enfermedad pulmonar intersticial, con aparición de pequeños focos de condensación bibasales. Éste patrón podría estar dado por toxicidad a quimioterapia. Ateromatosis calcificada de arterias coronarias.